Descripción de hallazgos: Árbol tráqueo-bronquial principal permeable. Pulmones bien insuflados, sin imágenes de condensación. Nódulo en vidrio esmerilado de 6 mm en segmento apical de LSD. Nódulo de 2 mm en la cisura mayor derecha. No se observa derrame pleural. Grandes vasos mediastínicos de trayecto y calibre normales. Tronco de arteria pulmonar mide 22 mm. Corazón de tamaño normal. No se observa linfonodos mediastínicos aumentados de tamaño.
Impresión: Nódulo pulmonar no sólido en LSD. Pequeño nódulo pulmonar derecho paracisural de naturaleza indeterminada. Se sugiere controlar.